Tomografía computada de tórax

Descripción de hallazgos:
Arbol traqueobronquial principal permeable. Grandes vasos mediastínicos de calibre normal. Mayor presencia y extensión del patrón de fibrosis pulmonar descrito, caracterizado por opacidades reticulares, panalización, bronquiectasias segmentarias, subsegmentarias y bronquiolectasias por tracción. Leve enfisema paraseptal apical bilateral, sin cambios No se observan focos de condensación ni nódulos pulmonares sospechosos. Escasos focos de vidrio esmerilado en lóbulos superiores. Adenopatías paraesofágicas derechas de hasta 11 mm, sin cambios. Corazón de tamaño normal. Placas calcificadas arteria coronaria derecha. No se observan lesiones óseas torácicas destructivas.

Impresión:
Enfermedad pulmonar intersticial difusa secundaria con patrón de UIP, con signos de progresión de su patrón fibrótico. Leve enfisema pulmonar. Ateromatosis de arterias coronarias.